Tomografía computada de tórax
Hallazgos: Árbol traqueo bronquial principal permeable. Masa pulmonar periférica espiculada y lobulada en el LSI, de aspecto neoplásico, que mide 3.6 x 3.4 cm en el plano axial, a no más de 10 mm de la superficie pleural en la región superior. Esta lesión se relaciona con bronquios subsegmentarios del lóbulo superior que no miden más de 3 mm. Algunas imágenes lineales alcanzan la pleura, sin embargo, no hay signos de infiltración de la pared torácica. Se observan dos nódulos pulmonares sólidos, el mayor de ellos mide 6 mm en el segmento anterior del lóbulo superior izquierdo y el menor mide 2 mm en el segmento superior del lóbulo inferior izquierdo. Enfisema paraseptal y centrolobulillar de predominio apical. No se observa derrame pleural ni neumotórax. Adenopatías supraclaviculares izquierdas (grupo 1), la mayor de 16 mm, asociado a adenopatías axilares ipsilaterales de hasta 15 mm, ambas con aumento de atenuación del tejido adiposo adyacente. Adenopatías mediastínicas, de ubicación paratraqueales (grupo 4 R), prevascular (grupo 3A), Subaórtica (grupo 5) subcarinales (G 7), hiliares bilaterales (G 10), de hasta 20 mm. La mayoría de las adenopatías presentan un centro hipodenso, con un realce periférico. Grandes vasos mediastínicos de trayecto y calibre normal. Corazón de tamaño normal. No se observa derrame pericárdico. Esqueleto óseo torácico sin alteraciones.
Impresión diagnóstica: Masa pulmonar apical izquierda, de aspecto neoplásico Nódulos pulmonares izquierdos pequeños, de naturaleza indeterminada. Adenopatías mediastínicas e hiliares ipsi y contralaterales; supraclaviculares y axilares izquierdas. Enfisema pulmonar.